Hallazgos:
Tráquea y bronquios principales permeables. Estructuras vasculares mediastínicas de trayecto y calibre normales. Escasas placas calcificadas en el arco aórtico y vasos supraaórticos. No se observan linfonodos mediastínicos aumentados de tamaño. Corazón de tamaño normal. Pericardio fino. Stent en arteria coronaria DA. Pequeño nódulo calcificado de aspecto benigno en el LSI. No se observan nódulos pulmonares sospechosos. No se observan imágenes de enfisema.